Informe de TC de tórax
Descripción de hallazgos: Examen técnicamente adecuado, con buena opacificación de la arteria pulmonar y sus ramas. No se observan defectos de llene en el árbol arterial pulmonar compatibles con trombos. Tronco de la arteria pulmonar de 27 mm de diámetro. Corazón aumentado de tamaño a expensas de las cámaras izquierdas, las que se observan dilatadas. Grandes vasos mediastínicos sin alteraciones. Árbol traqueo-bronquial principal permeable. Importante engrosamiento septal y del intersticio axial, asociado a opacidades en vidrio esmerilado confluentes, que muestran gradiente ápico basal. Enfisema pulmonar centrolobulillar y paraseptal. No se observan nódulos sospechosos. Leve derrame pleural bilateral con densidad de agua, sin signos de loculación. Adenopatías mediastínicas subcarinales e hiliares bilaterales, de hasta 11 mm. Superficies pleurales y pericardio sin alteraciones. Pericardio sin alteraciones. Esqueleto torácico sin lesiones. Aumento de tamaño de la glándula tiroides.
Impresión diagnóstica: Examen sin evidencias de tromboembolismo pulmonar. Signos de edema pulmonar agudo. Leve derrame pleural bilateral. Cardiomegalia a expensas de dilatación de las cámaras izquierdas. Enfisema pulmonar. Adenopatías mediastínicas e hiliares bilaterales. Bocio difuso.